Tomografía computada de tórax

Hallazgos:
Tráquea y bronquios principales permeables. A nivel del margen inferior en el segmento anterior del lóbulo superior derecho se observa una opacidad espiculada plana, con aspecto de cambios post quirúrgicos. No se demuestra comunicación del árbol bronquial al espacio pleural actual. Ha disminuido significamente el neumotórax derecho, tubo de drenaje pleural ingresando por vía intercostal inferior derecha con extremo distal dirigido hacia la región anterosuperior derecha. En ambos campos pulmonares hay opacidades parcheadas en vidrio esmerilado y áreas de relleno alveolar. Derrame pleural bilateral de similar cuantía que en estudio previo asociado a fenómenos atelectásicos de los segmentos posteriores de ambos lóbulos inferiores. Se ha retirado drenaje suprahepático. Ha disminuido significativamente el enfisema de partes blandas de la pared torácica. Resto sin variaciones significativas.